TC de tórax

Descripción de hallazgos:
Árbol traqueobronquial permeable. Pulmones sin imágenes de condensación. Múltiples nódulos pulmonares sólidos bilaterales de contornos lobulados, de distribución aleatoria y algunos agrupados, el mayor de ellos formado por la confluencia nódulos pequeños en el lóbulo superior derecho, de 14 mm. En pulmón izquierdo el de mayor tamaño mide 11 mm y se ubica en la língula. Finas bandas atelectásicas bibasales. Superficies pleurales y pericardio sin alteraciones. Grandes vasos mediastínicos de calibre conservado. Ateromatosis aórtica. Corazón de tamaño conservado. No se observan linfonodos mediastínicos aumentadas de tamaño. No se identifica lesiones óseas destructivas evidentes en el esqueleto torácico. Colección subhepática de similar tamaño al estudio previo. Colecistolitiasis.

Impresión:
Múltiples nódulos pulmonares sólidos con el aspecto implantes secundarios.